TOMOGRAFÍA COMPUTADA DE TÓRAX
HALLAZGOS: La aorta torácica es de calibre normal, alcanzando 28 mm segmento ascendente y 20 mm segmento descendente. La raíz aórtica de morfología tricúspide con diámetro de 28 mm. Leve ateroma del arco y segmento descendente de la aorta torácica. Troncos supraaórticos de origen convencional, permeables. No hay engrosamientos parietales que sugieran fenómenos de vasculitis en grandes vasos del tórax. Arteria pulmonar de calibre conservado. Corazón de tamaño normal. La tráquea y bronquios principales son permeables, parénquima pulmonar adecuadamente insuflados, sin imágenes de consolidación, ni nódulos. Superficies pleurales, pericardio sin alteraciones. No hay lesiones óseas destructivas torácicas.
IMPRESIÓN DIAGNÓSTICA: Examen sin evidencia de compromiso vasculítico de vasos del tórax ni en troncos supraaórticos. Ateromatosis aórtica leve.